Hallazgos: Vía aérea principal permeable. Pequeños nódulos sólidos pulmonares bilaterales de hasta 3 mm, sin cambios respecto a estudio previo. Trazas de enfisema centrolobulillar. No se observan focos de condensación ni derrame pleural. Corazón de tamaño normal. No se observa derrame pericárdico. Grandes vasos mediastínicos de trayecto y calibre normal. No se observan linfonodos aumentados de tamaño. Hernias diafragmáticas posteriores bilaterales con contenido adiposo, sin cambios. Cambios de la pared torácica que sugieren mastectomía izquierda. Esqueleto torácico sin lesiones traumáticas ni destructivas. Lesiones hipodensas hepáticas sin cambios.
Impresión diagnóstica: Enfisema pulmonar sin cambios respecto a estudio previo. Pequeños nódulos pulmonares bilaterales , inespecíficos, sin cambios.